Hallazgos: Árbol traqueo-bronquial principal permeable. No se observan imágenes de condensación. Dos nódulos calcificados de 3 mm en el segmento lateral del lóbulo medio y lóbulo superior derecho, ya presentes en estudio previo. Opacidades reticulares subpleurales y algunas zonas en vidrio esmerilado, asociado bronquiectasias por tracción y panalización, con gradiente apico-basal, sin cambios respecto a examen previo. Superficies pleurales sin alteraciones. Pericardio sin alteraciones. Grandes vasos mediastínicos de trayecto y calibre normales. Calcificaciones parietales aorticas y coronarias. No se observan linfonodos mediastínicos aumentados de tamaño. Linfonodo pretraqueal inferior derecho calcificado, ya presente en examen previo. Esqueleto torácico sin lesiones.
Impresión: Enfermedad pulmonar intersticial con patrón UIP sin cambios significativos. Ateromatosis calcica aortica y coronaria.